TOMOGRAFÍA COMPUTADA DE TÓRAX
HALLAZGOS: Examen limitado por artefacto de movimiento respiratorio. Vía aérea principal permeable. Focos de condensación - atelectasia en el segmento basal posterior de ambos lóbulos inferiores, y en la língula. Atelectasia sub segmentaria basal izquierda. Nódulo sólido subpleural en segmento anterior de lóbulo superior derecho de 4 mm. (Imagen 115). Nódulo sólido en segmento posterior de lóbulo superior derecho de 5 mm. (Imagen 112). Nódulo sólido de 8 mm en língula (imagen 168). Cardiomegalia. Ateromatosis calcificada de vasos coronarios. No se observa derrame pericárdico. No se observa derrame pleural. Tronco arteria pulmonar dilatado, mide 33 mm. Restantes grandes vasos mediastínicos de calibre conservado. Ateromatosis calcificada aorta y vasos supraaórticos. Adenopatías hiliares y mediastínicas de hasta 18 mm. Acuñamiento tejido del cuerpo vertebral T2. Imagen lítica expansiva, con tenido de densidad partes blandas en la cabeza humeral derecha. Imagen de aspecto quística renal izquierda de 46 mm.
IMPRESIÓN: Condensación - Atelectasia bibasales y en língula. Nódulos pulmonares bilaterales de carácter indeterminado. Adenopatías hiliares y mediastínicas, de naturaleza indeterminada. Cardiomegalia. Dilatación del tronco arteria pulmonar. Ateromatosis calcificada aórtica y de arterias coronarias. Acuñamiento cuerpo T2. Imagen lítica expansiva en la cabeza humeral derecha, de aspecto neoplásico. Imagen de aspecto quística renal izquierda.